Tomografía computada de tórax

Hallazgos:
Tráquea y bronquios permeables, de calibre conservado. Parénquima pulmonar de estructura normal, sin focos de condensación ni nódulos. No se observa derrame pleural. Grandes vasos de trayecto y calibre conservado. Corazón de tamaño normal. Linfonodos hiliares y mediastínicos sin alteraciones. Catéter de quimioterapia con extremo en vena cava superior.